Tomografía computada de tórax

Hallazgos:
Árbol traqueo-bronquial principal permeable. Bronquiectasia aislada en el segmento apical del lóbulo superior derecho. Leve engrosamiento bronquial difuso. Pulmones sin imágenes de condensación ni nódulos. Banda atelectásica del lóbulo inferior derecho. Quiste aéreo subpleural basal izquierdo, inespecífico, de 7 mm. Superficies pleurales y pericardio sin alteraciones. Corazón de tamaño normal. Grandes vasos mediastínicos de trayecto y calibre normales. Leve ateromatosis calcificada de la aorta. No se observa linfonodos mediastínicos aumentados de tamaño. Linfonodos cervicales inferiores izquierdos de hasta 10 mm. Esqueleto torácico sin lesiones destructivas. Secuelas de fracturas costales anteriores derechas. Pequeña lesión focal hepática hipodensa de aspecto quístico en el lóbulo izquierdo.

Impresión:
Examen sin hallazgos de diseminación torácica.